Tomografía computada de tórax

Antecedentes clínicos:
Observación tromboembolismo pulmonar versus neumonía.

Descripción de hallazgos:
Adecuada opacificación de la arteria pulmonar y de sus ramas principales, no identificando defectos de lleno sugerentes de tromboembolismo pulmonar. Tronco de la arteria pulmonar de 29 mm. Corazón de tamaño aumentado a expensas de ambas aurículas. Adecuada relación de las cámaras ventriculares, con relación VD / VI mayor de 1. Calcificaciones coronarias. Engrosamiento liso septal bilateral difuso. Aorta torácica de calibre normal, con placas parietales calcificadas en arco y aorta descendente. Los troncos supraaórticos también muestran calcificaciones parietales. Árbol traqueobronquial principal permeable. Engrosamiento bronquial difuso. Extenso de enfisema pulmonar centroacinar confluente de predominio en lóbulos superiores y paraseptal substancial. Algunas bulas enfisematosas alcanzan los 35 mm de diámetro. No identifico focos de condensación. Nódulo subpleural basal posterior izquierdo de 8 mm (imagen 289) y otro en el segmento lateral del lóbulo medio (imagen 243). Los restantes nódulos visibles son de predominio periférico y menores de 6 mm. Leve derrame pleural bilateral sin signos de loculación. Se asocian opacidades atelectásicas subsegmentarias basales posteriores bilaterales adyacentes al derrame y mayores a derecha. Linfonodos mediastínicos menores de 10 mm. Esqueleto torácico sin lesiones agresivas evidentes. Cambios degenerativos en columna dorsal.

Impresión:
Estudio sin signos de trombo embolismo pulmonar. Cardiomegalia con dilatación de biauricular y signos de congestión pulmonar. Leve derrame pleural bilateral. Enfisema pulmonar confluente y bulas enfisematosas. Nódulos pulmonares, indeterminados. Ateromatosis aórtica, supra aórtica y coronaria.